TC de tórax
Hallazgos: Árbol tráqueo-bronquial principal permeable. No se observa imágenes de condensación ni nódulos sospechosos. Superficies pleurales y pericardio sin alteraciones. Corazón de tamaño normal. Grandes vasos mediastínicos de trayecto y calibre conservado. No se observa linfonodos mediastínicos aumentados de tamaño. Adenopatías axilares bilaterales, de hasta 16 mm a izquierda. No se observa lesiones óseas destructivas. Primera costilla izquierda articulada a la segunda costilla ipsilateral.
Impresión: Adenopatías axilares bilaterales, inespecíficas.